TOMOGRAFÍA COMPUTADA DE TÓRAX

DESCRIPCIÓN DE HALLAZGOS:
Vía aérea central permeable. Han desaparecido los signos de bronquiolitis descritos previamente. No hay imágenes de condensación. Banda atelectásica en la língula. Las adenopatías mediastínicas han disminuido de tamaño, actualmente de aspecto normal. Algunas adenopatías axilares han disminuido de tamaño y otras se mantienen igual. No se observa derrame pleural ni neumotórax. Grandes vasos mediastínicos de calibre conservado, con placas de ateroma calcificadas aórticas y en troncos supraaórticos, sin cambios. Corazón de tamaño normal. No hay derrame pericárdico.

IMPRESIÓN DIAGNÓSTICA:
Remisión del foco de bronquiolitis infecciosa en el LID. Regresión de las adenopatías mediastínicas. Regresión parcial de las adenopatías axilares. Ateromatosis cálcica aórtica y de troncos supraaórticos, sin cambios